TC de tórax

Hallazgos:
Examen limitado por adquisición en espiración con artefacto de movimiento respiratorio en las bases. Vía aérea principal permeable. Atelectasia de las regiones posteriores de ambos pulmones. Leve derrame pleural bilateral. No se observa focos de condensación ni nódulos pulmonares de morfología sospechosa. Pequeños nódulos calcificados en lóbulos superiores, benignos. Grandes vasos mediastínicos permeables y de calibre normal. Calcificaciones parietales aórticas y en troncos supraaórticos. Corazón con dilatación y balonamiento del tercio apical del VI, que presenta hipodensidad subendocárdica, adelgazamiento parietal septoapical y una imagen lobulada en relación a la pared septal que protruye al lumen. No se observa derrame pericárdico. Calcificaciones en arterias coronarias. No se observaron adenopatías. Algunos linfonodos mediastínicos e hiliares derechos calcificados. Sin lesiones óseas de aspecto agresivo. Muy pequeña hernia hiatal por deslizamiento.

Impresión diagnóstica:
Secuela de infarto septoapical del VI con trombo apical intracavitario. Leve derrame pleural bilateral. Ateromatosis aortocoronaria.